Tomografía computada de tórax

Descripción de hallazgos:
Artefacto de movimiento que limita la evaluación del examen Tráquea y bronquios principales permeables. Pulmones sin imágenes de condensación. Opacidades en vidrio esmerilado y atelectasias subsegmentarias bibasales. Nódulos sólidos de 5 mm (imagen 50) y 2 mm (imagen 46) en segmento apical del lóbulo superior derecho. Nódulo sólido de 6 mm en el segmento basal lateral del lóbulo inferior derecho (imagen 114). Los nódulos descritos no presentan cambios significativos. Nódulo sólido de 4 mm en el segmento lingular inferior (imágen 112) no evidente en examen previo, en dicho segmento pulmonar presentaba atelectasia. No se observa derrame pleural. Corazón de tamaño normal. Pequeña cantidad de líquido pericárdico. Grandes vasos mediastínicos de trayecto y calibre normal. No se observa linfonodos mediastínicos aumentados de tamaño. Esqueleto torácico sin lesiones de aspecto agresivo. Signos de discopatía dorsal multisegmentaria. Pequeña hernia diafragmática posterior derecha a través de la cual protruye tejido adiposo.

Impresión diagnóstica:
Nódulos pulmonares sin cambios significativos en comparación con estudio previo.